INFORME DE TC DE TÓRAX
HALLAZGOS: Árbol traqueo bronquial principal permeable. Parénquima pulmonar áreas periféricas de opacidad reticular fina, y en vidrio esmerilado periférico, sin signos de fibrosis ni panalización. Mínimo enfisema paraseptal en segmento lateral de LM. No se observan focos de condensación. Nódulo de 5 mm, subpleural, en segmento basal lateral de LII. Grandes vasos mediastinicos de calibre normal. Corazón aumentado de tamaño. Pericardio sin alteraciones. No se observan linfonodos mediastinicos mayores a 10mm. Cambios degenerativos columna dorsal.
IMPRESIÓN: Opacidades intersticiales inespecíficas de predominio periférico, no se puede descartar enfermedad pulmonar difusa inicial.